Descripción de hallazgos: Tráquea y bronquios permeables, de calibre normal. Las extensas opacidades en vidrio esmerilado visibles en estudio previo han disminuido significativamente. En algunas zonas se han reemplazado por imágenes de relleno alveolar de ubicación peribronco vascular y periférica, con leve predominio de los lóbulos inferiores. Se asocian a dilatación bronquial. No se observa derrame pleural. Grandes vasos de trayecto y calibre conservado. Corazón de tamaño normal. Pericardio sin alteraciones. Linfonodos hiliares y mediastínicos normales. Lesiones óseas múltiples, en el contexto de su patología de base.
Impresión diagnóstica: Neumonía grave tratada. Disminución del compromiso pulmonar en extensión al comparar con estudio anterior. Focos de condensación en algunas zonas del compromiso previamente visible, que posiblemente corresponde a la evolución de su neumonía o a focos de neumonía organizada.